TC de tórax
Descripción de hallazgos: Árbol traqueobronquial principal permeable. Algunas áreas de vidrio esmerilado subpleural bibasal, posiblemente por hipoinsuflación. Atelectasia en segmento basal posterior izquierdo, sin cambios significativos. No identifico imágenes de condensación ni nódulos. Superficies pleurales y pericardio sin alteraciones. Corazón de tamaño normal. Arteria pulmonar algo dilatada, mide 31 mm. Los restantes grandes vasos mediastínicos de trayecto y calibre normales. Extensa ateromatosis aórtica parcialmente calcificada. No se observa linfonodos mediastínicos aumentados de tamaño. Esqueleto torácico sin lesiones agresivas. Espondilosis y osteocondrosis dorsal, con leve acuñamiento del cuerpo vertebral T11, de aspecto degenerativo. Secuelas de fracturas costales anteriores y posteriores izquierdas. El lóbulo tiroideo derecho está aumentado de tamaño, con un nódulo hipodenso de 7 mm de diámetro.
Impresión: Examen sin evidencia de diseminación torácica de primario conocido. Leve dilatación de la arteria pulmonar. Ateromatosis aórtica. Nódulo tiroideo derecho.